Informe de TC de tórax

Hallazgos:
Adecuada opacificación de la arteria pulmonar y sus ramas, sin identificar imágenes sugerentes de trombos. Corazón de tamaño normal, con adecuada relación de las cámaras ventriculares. Tronco de la arteria pulmonar de calibre conservado, mide 26 mm. Restantes grandes vasos mediastínicos de calibre y trayecto conservados. No se identifica derrame pleural ni pericárdico. Árbol traqueo-bronquial principal permeable. Áreas parcheadas de atenuación en vía esmerilado parcialmente confluentes, asociados a nódulos centrolobulillares con morfología de árbol en brotes de ambos lóbulos inferiores y lóbulo medio, asociado a opacidades lineales de engrosamiento septal, especialmente en ambas bases. No se observan nódulos sospechosos mayores de 5mm. Bandas atelectásicas bibasales, mayores a derecha. No se identifican linfonodos aumentados de tamaño. Esqueleto torácico sin lesiones infiltrativas.

Impresión:
Examen sin evidencia tromboembolismo pulmonar. Áreas parcheadas de vidrio esmerilados asociados a nódulos centrolobulillares con morfología de árbol en brote, que impresionan corresponder a proceso inflamatorio-infeccioso, con signos de bronquiolitis.